Informe de TC de tórax

Descripción de hallazgos:
Tráquea y bronquios principales permeables. Estructuras mediastínicas de trayecto y calibre normal. Escasas placas calcificadas en el arco aórtico. No se observa linfonodos mediastínicos aumentados de tamaño. Numerosos nódulos pulmonares bilaterales, sin cambios con respecto a exámenes previos. No se observa aparición de nuevas lesiones pulmonares. Corazón de tamaño normal. Pericardio fino.

Impresión:
Nódulos pulmonares bilaterales estables en tamaño.